Informe de TC de tórax

Descripción de hallazgos:
Árbol tráqueo - bronquial principal permeable. Pulmones con finas bandas atelectásicas bibasales. No se identifica imágenes de condensación. El nódulo hipercaptante del segmento basal medial del lóbulo inferior derecho descrito en examen previo ha desaparecido. No se observa nódulos mayores de 4 mm. Superficies pleurales y pericardio sin alteraciones. Corazón de tamaño normal. Grandes vasos mediastínicos de calibre y trayecto normales. Han aparecido algunos linfonodos paracardíacos bilaterales y retrocrurales derechos de hasta 8 mm. Esqueleto torácico sin lesiones traumáticas ni destructivas evidentes. Reservorio de quimioterapia en región pectoral izquierda con catéter con su extremo distal en vena cava superior.

Impresión diagnóstica:
Adenopatías paracardíacas bilaterales y retrocrurales derechas no presentes en examen previo.